Tomografía computada de tórax
Descripción de hallazgos: Árbol traqueo-bronquial principal permeable. No se observa imágenes de condensación. Nódulo subsólido de 5 mm en el segmento anterior del LSI (imagen 163) y nódulo sólido de 6 mm adyacente a un vaso en el segmento basal anteromedial del lóbulo inferior izquierdo (imagen 249), sin cambios respecto a examen previo e inicial del año 2007. No han aparecido otros nódulos. Mínimo enfisema pulmonar centrolobulillar. Superficies pleurales y pericardio sin alteraciones. Corazón de tamaño normal. Grandes vasos mediastínicos de trayecto y calibre normales. No se observa linfonodos mediastínicos aumentados de tamaño. Esqueleto sin lesiones destructivas. Discretos cambios degenerativos en columna dorsal. Esteatosis hepática difusa, el lóbulo hepático izquierdo impresiona de leve mayor tamaño que en 2007.
Impresión: Nódulos pulmonares izquierdos, estables en tamaño.